Descripción de hallazgos:
Se dispone de examen previo del 27 mayo 2010 para comparar. Han aparecido varios nódulos pulmonares subcentimetricos. Los nódulos preexistentes no han variado de tamaño. Persisten las áreas de reticulación con bronquiolectasias por tracción visibles en el segmento posterior del lóbulo superior derecho, que impresionan corresponder a cambios postactínicos. Broncocele y calcificaciones parenquimatosas en el lóbulo medio sin cambios. Tráquea y bronquios fuentes de calibre normal, permeables. No se observan linfonodos mediastínicos, hilares ni axilares aumentados de tamaño. Corazón normal. Ateromastosis calcificada aórtioca. Reservorio de quimioterapia en región pectoral izquierda, con catéter venoso vía vena subclavia izquierda, con extremo distal en vena cava superior.

Impresión:
Control Ca de mama y liposarcoma tratado, con aparición de varios nódulos pulmonares menores de 1 cm de diámetro.